Informe de TC de tórax

Hallazgos:
Árbol traqueo bronquial principal permeable. Compromiso pulmonar difuso caracterizado por la presencia de opacidades reticulares y panalización con gradiente ápico-basal, predominantemente subpleural. Se observa bronquiectasias por tracción y algunas áreas de vidrio esmerilado. Con respecto a examen previo disponible, los elementos de fibrosis no presentan variaciones. No se han agregado focos de condensación. Leve enfisema paraseptal. Nódulos pulmonares sin cambios al comparar con estudio previo. No se observa derrame pleural ni neumotórax. Corazón de tamaño normal. Grandes vasos mediastínicos de trayecto y calibre normales. No se observan linfonodos mediastínicos aumentados de tamaño. Linfonodo subaortico que mide 9 mm en su diámetro menor. Esqueleto torácico sin lesiones. Espondilosis dorsal.

Impresión diagnóstica:
Enfermedad pulmonar difusa fibrótica con patrón de UIP, sin cambios respecto a examen previo. Nódulos pulmonares estables.